TC DE TÓRAX

HALLAZGOS:
Alambres de esternotomía indemnes. Árbol tráqueo-bronquial principal permeable. Grandes vasos mediastínicos de trayecto y calibre normal. Pulmones bien insuflados, sin sombras de condensación ni nódulos. Banda residual en el segmento lingular. No se observa derrame pleural. No se observa linfonodos mediastínicos aumentados de tamaño. Corazón de tamaño normal. Puentes coronarios. No observo derrame pericárdico.